Tomografía computada de tórax
Descripción de hallazgos: Árbol traqueo-bronquial principal permeable. Secreciones endobronquiales a nivel del tercio inferior de la traquea y bronquio fuente derecho Discreto aumento de los focos pulmonares bilaterales. Aumento del derrame pleural bilateral, particularmente a izquierda. Corazón de tamaño normal. Pericardio fino. Cambios postquirúrgicos de revascularización coronaria. Grandes vasos mediastínicos de trayecto y calibre normales. Tronco de la arteria pulmonar mide 28 mm. Extensas ateromatosis parcialmente calcificada aortica, troncos supraaórticos y gruesas calcificaciones de las arterias coronarias. Linfonodos mediastinicos sin cambios. Atrofia renal izquierda. Resto del estudio sin cambios.
Impresión diagnóstica: Discreto aumento de los focos de condensación bilaterales. Moderado derrame pleural bilateral, de mayor cuantía. Extensa ateromatosis cálcica aórtica, tronco supraórticos y arterias coronarias. Nefropatía crónica izquierda.